Tomografía computada de tórax

Hallazgos:
Volúmenes pulmonares conservados. Se identifica al menos 7 pequeños módulos pulmonares, los mayores de aproximadamente 7 mm de diámetro, algunos de características sugerentes de benignidad (adosados a la superficie pleural) y otros de naturaleza indeterminada. En ambos pulmones se observa densidades irregulares perifericas y algunas formaciones quísticas pequeñas aisladas, compatibles con cambios acordes con la edad del paciente. En el lobulo inferior derecho se observa fenómenos de fibrosis localizada secundaria a gruesos osteofitos de las vértebras dorsales. Escasas imágenes de enfisema paraseptal. Tráquea y bronquios fuentes de trayecto y calibre conservado, identificándose un traqueocele en su páred posterolateral derecha, de aproximadamente 14 mm. No se observa linfonodos mediastínicos mayores de 10 mm en el eje menor. Corazón aumentado de tamaño a expensas de las cavidades izquierda. Aorta torácica de trayecto y calibre conservado, con pequeñas placas ateromatosas calcificadas en el cayado. Calcificaciones en arterias coronarias. No hay signos de derrame pericárdico, derrame pleural ni neumotórax. El estudio en ventana ósea no demuestra lesiones óseas.

Impresión:
Pequeños nódulos pulmonares de naturaleza indeterminada. Ateromatosis calcica aortica y coronaria.